TC de tórax

Antecedentes:
Enfermedad pulmonar intersticial. Neumonitis por hipersensibilidad vs UIP.

Hallazgos:
Tráquea y bronquios permeables. Persisten el aumento atenuación en vidrio esmerilado bilateral parcheado, con patrón en mosaico, y con evidencias de atrapamiento aéreo, similar al estudio anterior. También persiste un leve reticulado subpleural periférico. No se observan dilatación bronquial o panalización. En el lóbulo superior izquierdo han aparecido opacidades de ocupación del espacio aéreo peribronquial y que no estaban presente previamente, de aspecto inflamatorio. Opacidad nodular en el lóbulo superior izquierdo, sin cambios. No se observa derrame pleural. Aorta torácica y arteria pulmonar de calibre conservado. Corazón de tamaño normal. No se observan adenopatías hiliares o mediastínicas. Estructura ósea sin lesiones destructivas o infiltrativas.

Impresión:
Enfermedad pulmonar intersticial con patrón de neumonitis por hipersensibilidad. Leves cambios inflamatorios peribronquiales en el lóbulo superior izquierdo.